Informe de TC de tórax

Hallazgos:
Examen limitado por artefacto de movimiento respiratorio y estudio en expiración. Vía aérea principal permeable. Extenso derrame pleural bilateral. Atelectasia de los lóbulos inferiores y parte de los lóbulos superiores. No se observa neumotórax. Grandes vasos mediastínicos de calibre conservado. Corazón de tamaño normal. Linfonodos mediastínicos de tamaño normal. Catéter venoso yugular interno derecho con extremo insinuado en aurícula derecha.

Impresión:
Extenso derrame pleural bilateral, asociado a atelectasia de los lóbulos inferiores.